Tomografía computada de tórax

Hallazgos:
Árbol traqueo-bronquial principal permeable. Parénquima pulmonar sin imágenes de condensación. Pequeño nódulo calcificado de 2 mm en el segmento anterior del LSI, de aspecto benigno. Nódulo de vidrio esmerilado mal delimitado de 5 mm en el segmento lingular superior del LSI, posiblemente inflamatorio. Corazón de tamaño normal. No se observa derrame pericárdico. Grandes vasos mediastínicos de trayecto y calibre normales No se observan linfonodos mediastínicos aumentados de tamaño. No se observa derrame pleural. Esqueleto torácico sin lesiones óseas destructivas.

Impresión:
Nodulo subsolido pulmonar izquierdo posiblemente inflamatorio, se sugiere controlar.